TC de tórax
Hallazgos: Árbol tráqueo-bronquial principal permeable. Grandes vasos mediastínicos de trayecto y calibre normal. Pulmones bien insuflados, con tenues opacidades parcheadas en vidrio esmerilado de morfología nodular en ambos campos pulmonares que predominan en las regiones medias. No se observa derrame pleural. Linfonodo mediastínico superior derecho aumentado de tamaño, mide 12 mm. El resto de los linfonodos son de tamaño normal. Corazón de tamaño normal.
Impresión: Opacidades en vidrio esmerilado de carácter inespecífico que puede estar en contexto inflamatorio-infeccioso no bacteriano.